Tomografía computada de tórax
Hallazgos: Aorta torácica de calibre y trayecto conservados en todos sus segmentos. No se identifican flaps de disección. Placas de ateroma calcificadas marginales en la aorta torácica y arterias coronarias. Segmento Medida (mm) Anillo valvular aórtico Porción sinusal Unión sino-tubular Aorta ascendente proximal Aorta ascendente distal Arco aórtico transverso Arco aórtico distal Istmo Aorta descendente Aorta infradiafragmática Aorta a la altura del tronco celíaco Aorta a la altura de la arteria mesentérica superior Aorta a la altura de las arterias renales Aorta infrarrenal Tronco de la arteria pulmonar de 31 mm de diámetro. Corazón de tamaño normal. En la fase venosa se identifica menor captación del medio de contraste de la región ápico septal del ventrículo izquierdo. Linfonodos mediastínicos de tamaño normal. Superficies pleurales y pericardio sin alteraciones. Árbol traqueo-bronquial principal permeable. No se observan focos de condensación ni nódulos pulmonares mayores de 5 mm. Atelectasias subsegmentarias bibasales. Esqueleto torácico sin lesiones.
Impresión diagnóstica: Examen sin evidencia de disección aórtica. Menor realce del miocardio ápico septal del ventrículo izquierdo, que podría estar en contexto de isquemia en evolución. Correlacionar con exámenes y clínica. Ateromatosis cálcica aorto-coronaria.